Antecedentes clínicos: Ca renal derecho op 2006, crecimiento prostático Hallazgos Tráquea y bronquios fuentes de calibre normal, permeables; estos últimos presentan leve engrosamiento de sus paredes. Leve engrosamiento de las paredes bronquiales. Linfonodos mediastínicos levemente aumentados de tamaño, alcanzan 12 mm el mayor en el espacio paratraqueal izquierdo. Pequeño linfonodo calcificado en ventana aortopulmonar. Corazón de tamaño conservado, con leves signos de hipertrofia ventricular izquierda. Volúmenes pulmonares normales, identificándose imágenes de aspecto cicatriciales en ambos vértices pulmonares y en la periferia del segmento lateral del lóbulo medio. Pequeño nódulo calcificado en el segmento posterior del lóbulo superior derecho y en la língula que miden 3 y 4 mm respectivamente. Resto del parénquima pulmonar no demuestra otros hallazgos relevantes que consignar. No hay derrame pleural. Incidentalmente en cortes tomográficos bajos, se observa en el domo hepático entre los segmentos II y VIII, 2 lesiones focales hipodensas adyacentes, la mayor de ellas mide 15 mm que corresponde a un quiste hepático simple; la segunda lesión no es caracterizable dado su tamano (6 mm). Incidentalmente se observa nódulo hipodenso en el lóbulo tiroídeo derecho que mide 17 mm. No se observan lesiones óseas.

Impresión:
Lesión focal hepática hipodensa, no caracterizable dado su tamaño. Nódulo tiroídeo derecho, que se sugiere estudiar en forma dirigida con ecotomografía.